TC de tórax

Hallazgos:
Se logra adecuado contraste a nivel de arteria pulmonar y ramas segmentarias. No se observan defectos de llene sugerentes de trombos. Arteria pulmonar a nivel de la bifurcación de calibre aumentado, mide 32 mm. Cámaras cardiacas de tamaño normal con relación VD/VI menor a 1. Árbol tráqueo-bronquial principal permeable. Aorta torácica de calibre normal. Derrame pleural bilateral de moderada cuantía, algo mayor a derecha asociado a condensacion periférica con componente atelectásico en los segmentos basales de los lóbulos inferiores, posiblemente secundario al derrame.. Numerosos linfonodos mediastínicos, incluyendo compromiso del compartimiento prevascular y paracardíaco. Sonda enteral con extremo distal en tercio distal del esófago.

Impresión:
Examen negativo para tromboembolismo pulmonar. Cardiomegalia. Leve derrame pleural bilateral. Adenopatías mediastinicas